Informe de TC de tórax

Descripción de hallazgos:
Traquea y bronquios permeables, de calibre normal. En el parénquima se observan al menos 19 nódulos pulmonares que varían de tamaño entre 3 y 6 mm. de diámetro, el mayor de ellos en el segmento basal anterior del lóbulo inferior derecho. No se observan focos de condensación. Superficies pleurales normales. Grandes vasos de trayecto y calibre conservado. Corazón de tamaño normal. Pericardio sin alteraciones. Linfonodos hiliares y mediastínicos normales. Pequeño nódulo tiroideo izquierdo de 4 mm.

Impresión:
Nódulos pulmonares bilaterales de naturaleza indeterminada.